Informe de TC de tórax

Hallazgos:
Vía aérea principal permeable. Nódulos pulmonares derechos en los segmentos anterior del lóbulo superior, lateral del lóbulo medio y basal anterior del lóbulo inferior de hasta 4 mm, sin cambios. No han aparecido nuevos nódulos. Pequeños nódulos pulmonares calcificados bilaterales de hasta 3 mm, benignos. No hay focos de condensación. No se observa engrosamiento ni derrame pleural. Corazón de tamaño normal. Calcificaciones coronarias. Grandes vasos del mediastino de calibre normal. Ateromatosis cálcica aórtica y de troncos supraaórticos. Linfonodos mediastínicos de tamaño normal, algunos calcificados. No se observa lesión destructiva del esqueleto torácico. Calcificaciones mamarias.

Impresión diagnóstica:
Pequeños nódulos pulmonares derechos sin cambios. Ateromatosis cálcica aortocoronaria.